TC de tórax

Hallazgos:
Arteria pulmonar permeable, de calibre normal. Mide 19 mm a nivel del tronco, adecuadamente contrastada. No se observan defectos de llenado sugerentes de tromboembolismo pulmonar. Aorta de calibre normal. Corazón de tamaño normal, No se observa derrame pericardico. Relación VD/VI menor a 1. No se observan adenopatías mediastínicas. Traquea y bronquios principales permeables. Pulmones bien insuflados, no se observan focos de condensación ni masas pulmonares. No se observa derrame pleural.

Impresión:
Examen negativo para tromboembolismo pulmonar.